Tomografía computada de tórax

Hallazgos:
Tráquea y bronquios principales permeables. Pulmones bien insuflados, sin imágenes de condensación. Nódulo de 3 mm y de 4 mm en los segmentos superior y basal lateral del lóbulo inferior izquierdo (imágenes 155, 210, 215). Pequeño nódulo de 2 mm paracisural derecho (imagen 160). Superficies pleurales y pericardio sin alteraciones. Corazón de tamaño normal. Grandes vasos mediastínicos de trayecto y calibre conservado. No se observa linfonodos mediastínicos mayores de 10 mm. No se observa lesiones óseas traumáticas ni destructivas.

Impresión:
Pequeños nódulos pulmonares bilaterales de naturaleza indeterminada.